Descripción de hallazgos: Vía aérea principal permeable. Bronquiectasia cilíndrica del bronquio del segmento anterior del lóbulo superior derecho. Foco de relleno alveolar periféricos con broncograma aéreo en ambos vértices pulmonares y segmento anterior del lóbulo superior derecho. Múltiples nódulos en vidrio esmerilado de distribución aleatoria, el mayor de ellos mide 12 mm, en el segmento basal posterior del lóbulo inferior izquierdo. Nódulo sólido de 8 mm en lóbulo superior izquierdo (imagen 32). Superficies pleurales lisas. Grandes vasos del mediastino de calibre normal. Corazón de tamaño normal. No se observan adenopatías del mediastino. Fractura poco desplazada del arco anterior de la quinta costilla derecha.
Impresión diagnóstica: Múltiples nódulos pulmonares en vidrio esmerilado, posiblemente de origen inflamatorio, aunque en el contexto. No se puede descartar etiología neoplásica. El nódulo sólido del lóbulo superior izquierdo descrito es de mayor índice de sospecha. Se sugiere controlar. Focos periféricos de relleno alveolar de predominio en lóbulos superiores, de aspecto inflamatorio. Fractura costal derecha.